Tomografía computada de tórax

Hallazgos:
Se logra adecuado contraste a nivel de arteria pulmonar y ramas segmentarias. Se observa un pequeño defecto de llene central en el origen de la arteria segmentaria basal anterior del lóbulo inferior derecho, compatible con trombo. Otro dudoso defecto de llene se observa en rama subsegmentaria apical del lóbulo superior derecho. Aumento de tamaño del VI, mide aproximadamente 58 mm sin cambios respecto a examen previo. No se observa desviación del septo y con adecuada relación VD/VI menor a 1. Arteria pulmonar a nivel de la bifurcación de calibre normal. Resto de grandes vasos mediastínicos de trayecto y calibre normal. Placas ateromatosas calcificadas aorto coronarias y en origen de la subclavia y carótida común izquierdas. Árbol tráqueo-bronquial principal permeable. Pulmones bien insuflados, sin imágenes de condensación ni nódulos sospechosos. Pequeñas opacidades nodulares en árbol en brote en segmento lateral del lóbulo medio y basal lateral del LID. Persisten sin cambios las atelectasias subsegmentarias lingular con una pequeña imagen nodular calcificada en su interior y basal izquierda. Moderado enfisema centrolobulillar y paraseptal de predominio apical, sin cambios. No se observa derrame pleural ni neumotórax. Linfonodos mediastínicos de tamaño conservado.

Impresión diagnóstica:
Signos de tromboembolismo pulmonar segmentario en LID derecho y dudoso a nivel subsegmentario en LSD, sin signos de sobrecarga del ventrículo derecho. Signos de bronquiolitis aislada en lóbulo medio y lóbulo inferior derecho, de probable origen inflamatorio-infeccioso. Dilatación ventricular izquierda. Enfisema pulmonar. Ateromatosis cálcica aórtocoronaria y vasos supra aórticos.